Informe de TC de tórax

Hallazgos:
En esqueleto óseo se identifican múltiples lesiones escleróticas de aspecto agresivo en cuerpos vertebrales, costillas y esternón, compatibles con implantes metastásicos secundarios en esqueleto axial. Árbol traqueo-bronquial principal permeable. Pulmones adecuadamente insuflados. No se observa nódulos sospechosos ni imágenes de condensación. Pericardio y superficies pleurales sin alteraciones. Corazón de tamaño normal. Grandes vasos mediastínicos de trayecto y calibre conservados. Aterosclerosis aórtica. No se observan linfonodos mediastínicos aumentados de tamaño.

Impresión diagnóstica:
Hallazgos compatibles con compromiso metastásico óseo axial, según lo descrito.